Informe de TC de tórax
Hallazgos: Árbol traqueo-bronquial principal permeable. Engrosamiento de paredes bronquiales. Zonas de vidrio esmerilado de distribución parcheada difuso, asociado a engrosamiento de septos interlobulillares con patrón en "crazy paving" , de predominio peribroncovascular que compromete ambos campos pulmonares. Numerosos pequeños nódulos asociado a los focos de relleno alveolar y vidrio esmerilado de predominio en la bases No se observan nódulos sospechosos. Superficies pleurales y pericardio sin alteraciones. Corazón de tamaño normal. Grandes vasos mediastínicos de trayecto y calibre conservados. Ateromatosis calcificada aórtica, de vasos supraaórticos y coronaria. Adenopatía paratraqueal inferior derecha de 13 mm, e hiliares bilaterales de hasta 10 mm. Esqueleto torácico sin lesiones traumáticas ni destructivas evidentes
Impresión: Hallazgos pulmonares compatibles con compromiso infeccioso multifocal. El patrón es concordante con neumonía viral.